TOMOGRAFÍA COMPUTADA DE TÓRAX
ANTECEDENTES: Shock séptico.
DESCRIPCIÓN DE HALLAZGOS: Ascenso del hemidiafragma derecho. Vía aérea principal permeable. Tubo traqueal a 30 mm de la carina. Atelectasias segmentarias en lóbulos inferiores y língula. No se observa focos de condensación. Pequeño nódulo de 3 mm en el lóbulo medio. No se observa nódulos sospechosos. No se identifica derrame pleural. Disminución de calibre de la vena innominada, con desarrollo de colaterales en el hemitórax izquierdo. Restantes vasos mediastínicos permeables. El tronco arteria pulmonar mide 31 mm. Calcificaciones parietales aórticas y en troncos supraaórticos. Corazón aumentado de tamaño forma global. Calcificaciones extensas en arterias coronarias, no se observa derrame pericárdico. Signos de cirugía de revascularización miocárdica. Linfonodos mediastínicos de tamaño conservado. Glándula tiroides aumentada de tamaño, con nódulos bilaterales. Alambres de esternotomía. Aumento difuso de la densidad ósea, posiblemente en relación con nefropatía crónica. Catéter central derecho con extremo distal en vena subclavia derecha.
IMPRESIÓN: Atelectasias bibasales. Cardiomegalia. Signos de trombosis venosa crónica braquiocefálica izquierda. Ateromatosis aortocoronaria. Leve dilatación del tronco de la arteria pulmonar. Bocio nodular.